TC DE TÓRAX

HALLAZGOS:
Árbol tráqueo bronquial principal permeable. Engrosamiento de las paredes bronquiales. Algunas bronquiectasias cilíndricas y quísticas en los lóbulos inferiores. Atelectasia parcial lingular. No se observa focos de condensación. Leve enfisema centrolobulillar. El parénquima pulmonar presenta un tenue patrón de atenuación en mosaico, con zonas de menor densidad y menor número de estructuras vasculares. No se observa nódulos pulmonares sospechosos. Superficies pleurales sin alteraciones. No se observa derrame pleural. Corazón de tamaño normal. Pericardio sin alteraciones. Calcificaciones en arterias coronarias. El tronco de la arteria pulmonar mide 33 mm de diámetro y la aorta ascendente mide 32 mm. La aorta descendente torácica presenta dos dilataciones saculares, la mayor de 38 mm a la altura de la vena pulmonar inferior derecha y otra en su segmento supradiafragmático. Placas calcificadas aórticas y de los vasos supraaórticos. No se observa adenopatías mediastínicas. Algunos ganglios mediastínicos calcificados. Esqueleto torácico sin lesiones infiltrativas. Secuela traumática costal derecha. Pequeñas imágenes hipodensas tiroideas bilaterales. Aumento de tamaño del lóbulo tiroideo izquierdo. Pequeñas calcificaciones mamarias bilaterales. Hernias diafragmáticas posteriores con contenido adiposo.

IMPRESIÓN DIAGNÓSTICA:
Bronquiectasias bibasales y algunos signos tomográficos de enfermedad de la vía aérea pequeña. Atelectasia parcial lingular. Leve enfisema pulmonar. Aumento de calibre del tronco arterial pulmonar. Aneurismas de aorta descendente. Ateromatosis aortocoronaria y de los vasos supra aórticos. Bocio y pequeños nódulos tiroideos.